TC DE TÓRAX

HALLAZGOS:
Arbol tráqueo bronquial principal permeable. Persiste un pequeño nódulo subpleural en el lóbulo medio sin variación. Persisten signos de enfisema pulmonar moderado asociado a fibrosis cortical en lóbulos inferiores, sin variaciones significativas. No observo derrame pleural. Grandes vasos mediastínicos de calibre normal, ateromatosis significativa de la aorta descendente. Corazón de tamaño normal. No observo alteraciones pericárdicas. No observo adenopatías mediastínicas. En forma incidental se observa un lipoma intramuscular del músculo redondo mayor derecho, sin variaciones significativas respecto a estudios previos.

IMPRESIÓN:
Control de enfermedad neoplásica, sin variaciones significativas respecto a control previo.